Hallazgos:
El compromiso mediastínico permanece sin variaciones significativas y las adenopatías axilares han disminuido de tamaño, sin embargo los nódulos pulmonares que se observaban en estudio anterior han aumentado significativamente tanto en número como en tamaño y se distribuyen difusamente en ambos campos pulmonares, especialmente en segmentos basales de los lóbulos inferiores y las regiones apicales de ambos pulmones. En el segmento anterior del lóbulo superior izquierdo se observa un foco de condensación periférica densa, donde previamente se visualizan varios pequeños nódulos. Superficies pleurales normales. Grandes vasos de calibre normal. Arteriosclerosis aórtica. Corazón de tamaño normal. Pericardio sin alteraciones. Vía venosa con extremo insinuado en aurícula.

Impresión diagnóstica:
Aumento significativo del compromiso pulmonar al comparar con estudio previo de marzo. Compromiso mediastínico estable. Disminución del tamaño de adenopatias axilares.